TC DE TÓRAX

HALLAZGOS:
Vía aérea principal permeable. No se observa focos de condensación. Tenues opacidades en vidrio esmerilado en los segmentos basales del lóbulo inferior izquierdo. Leve enfisema pulmonar paraseptal. Dos nódulos pulmonares sólidos en el segmento basal posterior del lóbulo inferior izquierdo de 12 y 14 mm (imagen 244). Otros pequeños nódulos de hasta 4 mm en el mismo segmento. Pequeño nódulo de 3 mm en el segmento posterior del lóbulo superior derecho (imagen 157). Derrame pleural laminar bilateral. Extensas placas de ateroma parcialmente calcificadas aórticas y en troncos supraaórticos, algunas de superficie irregular en la aorta descendente. Catéter de hemodiálisis derecho con extremo distal en vena cava superior. Contenido hipodenso en la vena yugular interna derecha y excéntrico en la vena cava superior, compatibles con trombos. Corazón de tamaño conservado. Calcificaciones en arterias coronarias. No se observa derrame pericárdico. Linfonodos mediastínicos de tamaño normal. Pequeños nódulos tiroideos bilaterales, el mayor hipodenso a derecha de 10 mm. Hernia hiatal con contenido adiposo y líquido. Esqueleto torácico sin lesiones infiltrativas.

IMPRESIÓN DIAGNÓSTICA:
Nódulos pulmonares bilaterales de naturaleza indeterminada. Tenue vidrio esmerilado del lóbulo inferior izquierdo, que puede ser de origen inflamatorio. Trombosis venosa yugular interna derecha y parcial de vena cava superior. Leve enfisema pulmonar. Ateromatosis aortocoronaria. Nódulos tiroideos.